Hallazgos: Árbol traqueobronquial principal permeable. Nódulo de 2 mm en el segmento lateral del lóbulo medio (imagen 189) y de 2 mm en el segmento superior del lóbulo superior izquierdo (imagen 162). Atelectasia subsegmentaria basal izquierda. Falta de representación de la vena yugular interna, y vena innominada, sin cambios, compatible con trombosis crónica y desarrollo de colaterales. Corazón de tamaño normal. Calcificaciones coronarias. Leve engrosamiento pericárdico. No se observa derrame. No se observa derrame pleural. Grandes vasos mediastínicos permeable. Dilatación aneurismática de la aorta ascendente hasta 45 mm, sin cambios. Ateromatosis cálcica aórtica y de vasos supra aórticos. Como variante anatómica se identifica origen aberrante de la arteria subclavia derecha. Reservorio subcutáneo en pared torácica superior derecha con extremo distal del catéter a nivel del tronco venoso derecho Tráquea y bronquios principales permeables. Bandas de atelectasia en ambas bases pulmonares. Esqueleto torácico sin lesiones óseas traumáticas ni infiltrativas evidentes.
Impresión: Leve engrosamiento pericárdico, con resolución del derrame pericárdico. Nódulos pulmonares de naturaleza indeterminada, sin cambios. Secuelas de trombosis no recanalizada antigua de vena yugular interna y tronco venoso izquierdos con circulación colateral. Dilatación aneurismática de aorta ascendente. Ateromatosis cálcica aortocoronaria.